TC de tórax

Hallazgos:
Tráquea y bronquios fuentes permeables. Tubo traqueal con extremo a aproximadamente a 46 mm de la carina. Ocupación completa por contenido hipodenso del bronquio para el lóbulo inferior derecho. Disminución de calibre y engrosamiento parietal de los bronquios lobares izquierdos. Menor volumen del pulmón izquierdo. Lesión nodular sólida adyacente al hilio pulmonar izquierdo, de límites parcialmente definidos, que mide aproximadamente 34 x 23 mm, que contacta las estructuras vasculares, las que se encuentran permeables. Atelectasia completa de los lóbulos inferiores, con imágenes hipodensas redondeadas periféricas en el lóbulo inferior derecho, de aspecto necrótico. Pequeñas opacidades de relleno alveolar y bandas densas retráctiles en lóbulo superior izquierdo. Tenues opacidades en vidrio esmerilado peribroncovasculares en el lóbulo superior derecho, inespecíficas. Leve derrame pleural izquierdo. No se observan linfonodos mediastínicos aumentados de tamaño. Tronco de arteria pulmonar mide 30 mm. Aorta de calibre normal con algunas placas ateromatosas cálcicas en el arco. Corazón de tamaño normal. Lesiones líticas múltiples en cabeza humeral derecha, cuerpos vertebrales y elementos posteriores dorsales y 5to a 9no arcos costales izquierdos. Numerosas imágenes escleróticas nodulares en esqueleto torácico. Fracturas costales bilaterales de aspecto antiguo. Nódulo hipodenso de 12 mm en el lóbulo tiroideo derecho. Nódulo sólido suprarrenal izquierdo de 25 mm. Sonda enteral avanzada a abdomen. Colelitiasis.

Impresión:
Nódulo pulmonar sólido central izquierdo de aspecto neoplásico. Atelectasia del lóbulo inferior izquierdo. Atelectasia del lóbulo inferior derecho con signos de obstrucción bronquial, posiblemente por secreciones. Leve derrame pleural izquierdo. Múltiples lesiones óseas líticas en esqueleto torácico y nódulo suprarrenal izquierdo compatibles con implantes secundarios. Ateromatosis aórtica.